Tomografía computada de tórax
Hallazgos: Árbol traqueo-bronquial principal permeable. Pulmones adecuadamente insuflados, sin imágenes de condensación ni nódulos mayores a 4 mm. Corazón de tamaño normal. Grandes vasos mediastínicos de trayecto y calibre normales. No se observan linfonodos mediastínicos aumentados de tamaño. Esqueleto torácico sin lesiones traumáticas ni infiltrativas evidentes. Clips quirúrgicos en lecho vesicular. Imagen nodular en mama izquierda de 20 x 24 mm, de densidad quística, con algunas calcificaciones periféricas.
Impresión diagnóstica: Examen sin hallazgos patológicos. Nódulo de mama izquierda